HALLAZGOS:
Moderado artefacto de movimiento respiratorio, que degrada la calidad del estudio. Tráquea y bronquios fuentes permeables, con engrosamiento y calcificación bronquial difusa. Se observan segmentos de menor calibre en bifurcaciones de los bronquios segmentarios. Tráquea Traqueocele posterolateral derecho. Finas opacidades lineales y reticulares subpleurales bibasales. Extenso enfisema centrolobulillar y paraseptal con mayor compromiso de los lóbulos superiores y presencia de bullas de hasta 30 mm. No se observa nódulos pulmonares sospechosos. Leve neumotórax izquierdo, con tubo pleural posicionado en la cisura mayor. Derrame pleural laminar bilateral. Atelectasias bibasales. Corazón de tamaño normal. Pericardio sin alteraciones. Grandes vasos mediastínicos de trayecto normal. Calcificaciones parietales en aorta, vasos supraaórticos y arterias coronarias. No se observan linfonodos mediastínicos mayores de 10 mm. Esqueleto torácico sin lesiones traumáticas ni infiltrativas evidentes. Extenso enfisema de las partes blandas del tórax, regiones cervicales y supraclaviculares, mayor a izquierda. Imágenes hipodensas corticales renales izquierdas, posiblemente a quistes. Pequeña calcificación alargada en el seno renal derecho, aparentemente de origen vascular.

IMPRESIÓN:
Leve neumotórax izquierdo. Severo enfisema de partes blandas cervical y torácico, mayor a izquierda. Extenso enfisema pulmonar. Derrame pleural laminar bilateral. Ateromatosis aórtica, de troncos supraaórticos y de arterias coronarias.